Hallazgos:
Árbol tráqueo-bronquial principal permeable. Grandes vasos mediastínicos de trayecto y calibre normal. Pulmones bien insuflados, sin sombras de condensación. Pequeños nódulos bilaterales localizados en las siguientes ubicaciones - Cinco en el lobulo superior derecho de 2 a 5 mm de diámetro. - Tres nódulos de 3 mm en el lóbulo inferior izquierdo. - Un nódulo de 4 mm en segmento anterior del LSI. No se observa derrame pleural. No se observa linfonodos mediastínicos aumentados de tamaño. Corazón de tamaño normal. Nódulo de densidad heterogéneo en lóbulo tiroideo izquierdo de 30 mm de diámetro.

Impresión:
Nódulo tiroideo izquierdo. Pequeños nódulos pulmonares de naturaleza indeterminada.